TC de tórax
Descripción de hallazgos: Árbol traqueo-bronquial principal permeable. No se identifican imágenes de condensación ni nódulos pulmonares. Opacidades en vidrio esmerilado difusas bilaterales, algo mayores que en estudio previo, en los lóbulos superiores tienen distribución centrolobulillar confluente y que han ido en aumento progresivo desde el 2015. Leve engrosamiento septal liso en el lóbulo superior derecho. Leve enfisema centroacinar, de predominio a derecha. Leve derrame pleural bilateral, mayor a izquierda, asociado a atelectasias pasivas bibasales. Escaso derrame pericárdico. Corazón de tamaño normal. Calcificaciones coronarias. Ateromatosis aórtica y de vasos supraaórticos. Signos de trombosis venosa crónica yugular bilateral e innominada, con presencia de circulación colateral en pared torácica anterior y en mediastino. Las venas cavas también están disminuidas de calibre. Catéter venoso de hemodiálisis ingresando por confluencia yugulo-subclavia derecha, con extremo distal insinuado en la vena cava inferior. No se observan linfonodos mediastínicos aumentados de tamaño. Adenopatías axilares de hasta 12 mm, sin cambios. Alteración de la densidad ósea compatible con nefropatía crónica. Fractura no desplazada del 11º arco costal izquierdo.
Impresión: Trombosis venosa crónica yugular bilateral y braquiocefálica izquierda. Estenosis acentuada de venas cavas. Algunos signos de edema pulmonar. Leve derrame pleural bilateral y escaso derrame pericárdico. Vidrio esmerilado difuso bilateral, inespecífico, pudiera reflejar depósito de calcio pulmonar en contexto de nefropatía crónica. Enfisema pulmonar. Ateromatosis aortocoronaria. Adenopatías axilares derechas, sin cambios.